Tomografía computada de tórax

Hallazgos:
Árbol traqueo bronquial principal permeable. Leve enfisema pulmonar. En el segmento posterior del lóbulo inferior izquierdo se visualizan pequeñas opacidades en vidrio esmerilado, una de ellas de morfología nodular, inespecíficas, posiblemente inflamatorias. No se identifican focos de condensación, ni otros nódulos mayores a 4 mm. Ascenso gástrico en el aspecto posterior y posterolateral de la cavidad torácica derecha. Pleura y pericardio sin alteraciones. Corazón de tamaño conservado. Grandes vasos mediastínicos de trayecto y calibre conservado. No se identifican lesiones óseas destructivas en este examen. Se ha retirado vía venosa central, presente en examen previo.

Impresión:
Opacidades en vidrio esmerilado en la base izquierda, inespecíficas, posiblemente de origen inflamatorio.